Tomografía computada de tórax
Hallazgos: Tráquea y bronquios permeables, de calibre conservado. No se observan focos de condensación ni nódulos sospechosos. Focos de aumento de atenuación en vidrio esmerilado bilateral, asociado a engrosamiento de septos inter lobulillares e intralobulillar que le dan aspecto de empedrado, especialmente en el lóbulo inferior derecho. Estas alteraciones tienen distribución parchada con predominio basal y en la periferia pulmonar. Respeto parcial de los senos costofrénicos. No se observan signos de atrapamiento aéreo o sospechosos de fibrosis. No se observa derrame pleural. Grandes vasos del mediastino de trayecto y calibre conservado. Corazón de tamaño normal. Pericardio sin alteraciones. Linfonodos mediastínicos levemente aumentados de tamaño, de hasta 11 mm. Adenopatías paracardiacas y en las cadenas mamarias. Adenopatías cervicales inferiores y axilares bilaterales, estas últimas las de mayor tamaño de hasta 2,7 cm de diámetro máximo. Hernia hiatal por deslizamiento. No se observan lesiones óseas destructivas.
Impresión: Adenopatías mediastínicas, cervicales inferiores y axilares. Patrón de atenuación en vidrio esmerilado bilateral que puede estar en el contexto de un compromiso pulmonar de su enfermedad de base.